HALLAZGOS: Árbol traqueo-bronquial principal permeable. Secreción en tráquea. Pulmones sin imágenes de condensación. Atelectasias subsegmentarias en segmentos anterior y lateral del LII y en segmento posterior del LID. Nódulos pulmonares bilaterales, los de mayor tamaño corresponden a un nódulo sólido subpleural de hasta 10 mm de diámetro en segmento apical del LSI (Imagen 27) y opacidad nodular mal definida en vidrio esmerilado de hasta 6 mm de diámetro (imagen 81). Superficies pleurales y pericardio sin alteraciones. Corazón aumentado de tamaño a expensas de cámaras cardíacas izquierdas. Marcapasos bicameral con electrodos en el ventrículo y aurícula derechos. Grandes vasos mediastínicos de trayecto y calibre normales. Placas ateromatosas en válvula aórtica, arterias coronarias, aórta torácica y abdominal y vasos supra aórticos. No se observan linfonodos mediastínicos aumentados de tamaño. Marcapaso en tejido subcutáneo de región pectoral izquierda. Esqueleto torácico sin lesiones traumáticas ni infiltrativas evidentes. Leves cambios degenerativos de la columna dorsal. En imágenes de abdomen superior se observa lesión exofítica de aspecto quístico renal derecha de hasta 24 mm y atrofia renal izquierda.
IMPRESIÓN DIAGNÓSTICA: Nódulos pulmonares bilaterales de naturaleza indeterminada. Aterosclerosis aórtica y coronaria. Cardiomegalia. Quiste renal derecho de aspecto simple y atrofia renal izquierda.